Antecedentes clínicos:
Baja de peso. Sudoración nocturna. Obs neoplasia.

Descripción de hallazgos:
Tráquea y bronquios permeables. Bronquiectasias cilíndricas en el lóbulo medio y segmentos basales de los lóbulos inferiores, sin cambios inflamatorios actuales. No se observan focos de condensación ni nódulos mayores de 3 mm. Superficies pleurales normales, sin derrame. Aorta torácica y arteria pulmonar de calibre conservado. Cambios ateromatosos en la pared aórtica. Corazón de tamaño normal. No se observan adenopatías mediastínicas o hiliares. Tiroides levemente aumentada de volumen, de estructura heterogénea y nodular. Linfonodos cervicales inferiores y axilares normales. Pequeña hernia de diafragmática posterior izquierda con contenido adiposo. Fractura por aplastamiento del cuerpo de T11 y L1. No se observan lesiones óseas líticas o infiltrativas.

Impresión:
Examen sin hallazgos sugerentes de una enfermedad neoplásica en el tórax. Bronquiectasias cilíndricas bilaterales. Aterosclerosis aórtica y coronaria. Bocio nodular. Fracturas por aplastamiento de cuerpos vertebrales.